HALLAZGOS: Arteria pulmonar permeable, de calibre normal. No se observan defectos de llene en sus ramas principales, que sugieran tromboembolismo pulmonar. Aorta permeable, de calibre normal. Corazón de tamaño normal, relación VD/VI menor de 1. No se observa linfonodos mediastínicos aumentados de tamaño. Árbol tráqueo-bronquial principal permeable. Pulmones bien insuflados, sin imágenes de condensación ni masas. No se observa derrame pleural.
IMPRESIÓN: Examen sin signos de tromboembolismo pulmonar.